INFORME DE TC DE TÓRAX
HALLAZGOS: Examen limitado por abundante artefactos de movimiento respiratorio. Buena opacificación de la arteria pulmonar y sus ramas. A nivel de las ramas arteriales subsegmentarias anteriores del LSD y LID se observan algunos defectos de llene del endovasculares perifericos compatibles con trombos. Tronco de la arteria pulmonar dilatada, mide 36 mm de diámetro. Dilatación aneurismática del segmento distal de la aorta torácica que mide hasta 38 mm de diámetro. Ateromatosis calcificada de la aorta torácica y sus ramas coronarias y supraaorticas. Corazón aumentado de tamaño a expensas del crecimiento de AD y orejuela . Relación VD/VI < 1, en rango normal. Derrame pericárdico. No se observan linfonodos mediastínicos aumentados de tamaño. Árbol traqueo-bronquial principal permeable. Derrame pleural bilateral, mayor a derecha, de moderada a severa cuantía, asociado a atelectasias pasivas posteriores y basales bilaterales. No se observan imágenes de condensacion ni nódulos. Aplastamiento del cuerpo vertebral de L1
IMPRESIÓN DIAGNÓSTICA: Signos de trombosis pulmonar de las ramas subsegmentarias del segmento anterior del LSD y LID ¿crónica? Derrame pleural y atelectasias bilaterales. Cardiomegalia. Derrame pericárdico. Dilatación del tronco de la arteria pulmonar Dilatación aneurismática aortica. Ateromatosis calcificada aortocoronaria Aplastamiento del cuerpo vertebral de L1